Tomografía computada de tórax
Descripción de hallazgos: Árbol tráqueo bronquial principal permeable, con disminución de volumen del pulmón derecho secundario a lobectomía inferior. Múltiples nódulos sólidos pulmonares bilaterales, el de mayor tamaño mide 8 mm en el segmento anterior del lóbulo superior derecho (Imagen 72), todos de similar tamaño al examen anterior. No han aparecido nuevos nódulos ni signos de linfangitis. Patrón en mosaico bilateral, compatible con bronquilitis obliterante, de similares características que examen anterior. Banda atelectásica lingular. Corazón de tamaño normal. Grandes mediastínicos de calibre y trayecto conservado. Placas ateromatosas calcificadas de pared aórtica. Arteria pulmonar mide 28 mm. No observan linfonodos mediastínicos aumentados de tamaño. Tenue engrosamiento de la pleural lateral de aspecto cicatricial. Irregularidad de arcos posteriores costales derechos, de aspecto cicatricial y foco enostósico de glenoide derecha. Hernia hiatal.
Impresión diagnóstica: Control de nódulos pulmonares sin cambios significativos respecto al examen anterior.